Hallazgos:
Persiste la gruesa banda parenquimatosa de aspecto atelectásico en el lóbulo superior izquierdo sin variaciones. Nódulos pulmonares ubicados en el lóbulo inferior izquierdo no presentan cambios en la serie radiológica. Discreto compromiso parenquimatoso de aspecto reticular en la periferia de ambos pulmlones mayor en las regiones basales. Grandes vasos de calibre normal. Ateromatosis aórtica y de arterias coronarias. By pass coronario. Corazón de tamaño normal. No se observa linfonodos hiliares o mediastínicos aumentados de tamaño. Glándulas suprarrenales normales. Suturas metálicas y esternales continuas.

Impresión:
Gruesa banda atelectásica en el lóbulo superior izquierdo sin cambios. Nódulos pulmonares izquierdos sin cambios al comparar con estudios previos. Leves signos de enfermedad pulmonar intersticial. Ateromatosis aórtica y de arterias coronarias.